Tomografía computada de tórax
Hallazgos: Masa pulmonar cavitada en segmento superior de LID de 28 x 41 mm de diámetros mayores en el plano axial, contacta ampliamente la pleura por cara posterior, sin evidencia de invasión de pared. Opacidades reticulares con áreas de panalización de predominio basal y periférico, asociado a bronquiectasias y bronquioloectasias por tracción. Atelectasia segmentaria del lóbulo superior derecho. Adenopatías hiliares derechas confluentes de hasta 30 mm que comprimen bronquios intermediario y segmentario anterior para el LSD, ademas de las ramas correspondientes de la arteria pulmonar. Adenopatías mediastínicas confluentes en situación paraórtica de hasta 18 mm, paratraqueales inferiores de hasta 19 mm y subcarinales de hasta 23 mm Grandes vasos mediastínicos de trayecto y calibre normal, con calcificaciones aórtica y coronarias. Cirugía de revascularizacion coronaria. No se observa derrame pleural. Corazón de tamaño normal.
Impresión: Masa pulmonar del LID compatible con primario broncogenico, con extensión nodal hiliar derecha y mediastínica bilateral. Enfermedad pulmonar difusa con elementos de fibrosis de patrón tipo UIP.